Antecedentes clínicos de Ca cérvico-uterino en control. Se dispone tomografía computada previa del 12 de febrero del 2019 para comparar. Hallazgos. Tráquea y bronquios de calibre normal, permeables. Persisten pequeños nódulos pulmonares de 3 y 3mm en segmento superior y basal lateral del lóbulo inferior derecho (imágenes de 110 y 142) que no han variado respecto del control previo. No se han agregado nuevas lesiones nodulares pulmonares ni áreas de condensación. No hay evidencias de derrame pleural. Corazón de tamaño normal. Arteria pulmonar de calibre conservado. Aorta calibre y trayecto normales. Vena cava superior y tronco vasculares supraaórticos de calibres conservados. Hiperplasia tímica sin variación. Catéter yugular derecho con extremo distal en unión cavo atrial. No se han agregado adenopatías en mediastino. No se identifican nuevas lesiones óseas.

Impresión diagnóstica:
Nódulos pulmonares derechos estables. No hay variación respecto del control previo.